Informe de TC de tórax
Hallazgos: Árbol traqueobronquial principal permeable. No se observan focos de condensación ni nódulos sospechosos. Superficies pleurales y pericardio sin alteraciones. Corazón de tamaño normal. Grandes vasos mediastínicos de trayecto y calibre normales. Remanente clínico y mediastino anterior. No se observan linfonodos mediastínicos, hiliares ni axilares mayores a 10 mm. Esqueleto torácico sin lesiones de aspecto agresivo o infiltrativo.
Impresión: Estudio torácico sin hallazgos patológicos.